Tomografía computada de tórax

Hallazgos:
Se obtiene contraste adecuado de la arteria pulmonar y sus ramas. Tronco de la arteria pulmonar mide 2.8 cm de diámetro. La relación ventrículo derecho-ventrículo izquierdo es menor de 1. No identifico defectos de llene sugerentes de trombos. Pulmones hipoinsuflados, asociados a atelectasias de los segmentos basales de ambos lóbulos inferiores. Se observa derrame pleural bilateral de leve cuantía sin realce de las hojas parietales ni signos de loculación. Árbol traqueobronquial principal permeable con impactaciones mucosas distales en ambos lóbulos inferiores. Aorta torácica de calibre normal. No observo linfonodos mediastínicos aumentados de tamaño.

Impresión diagnóstica:
Examen negativo para tromboembolismo pulmonar. Leve derrame pleural bilateral asociado a condensaciones atelectásicas bibasales.